INFORME DE TC DE TÓRAX
HALLAZGOS: En el territorio vascular pulmonar no se observan defectos de llene que sugieran tromboembolismo. El tronco de la arteria pulmonar principal mide 34 mm. Corazón aumentado de tamaño en forma global. En situación paratraqueal se observa un linfonodo paratraqueal aumentado de tamaño. Hay otra imagen de baja densidad que puede corresponder a un receso pericárdico. Hernia hiatal por deslizamiento. Tráquea y bronquios permeables, de calibre conservado. Pulmones hipoinsuflados. Derrame pleural bilateral leve, algo mayor a derecha asociado a condensación atelectásica en las regiones posteriores de los lóbulos inferiores. Cortes visibles del abdomen destaca un engrosamiento del plano perirrenal izquierdo Linfonodos mesentéricos aparentemente aumentados de tamaño.
IMPRESIÓN DIAGNÓSTICA: Examen sin evidencias de tromboembolismo pulmonar. Corazón aumentado de tamaño. Aumento de calibre del tronco de la arteria pulmonar. Derrame pleural bilateral y condensación atelectásica basal posterior asociado al derrame. Hernia hiatal.